Informe de TC de tórax
Hallazgos: Vía aérea central permeable. No se observa neumomediastino. No se observan focos de condensación ni derrame pleural. No se observa neumotórax. Corazón de tamaño normal. Grandes vasos mediastínicos de trayecto calibre conservado. No se oberva imagen sugerente de hematoma mediastinico Esqueleto torácico sin lesiones traumáticas ni de aspecto agresivo.
Impresión: Examen torácico sin hallazgos patológicos.